TC de tórax
Descripción de hallazgos: Traquea y bronquios permeables, de calibre conservado. Persisten los nódulos pulmonares pequeños, sin cambios al comparar con estudio anterior, así como también la opacidad en vidrio esmerilado alargada en el lóbulo inferior izquierdo. No han aparecido otros nódulos. No se observan focos de condensación ni derrame pleural. Grandes vasos del mediastino de trayecto y calibre conservado. Corazón de tamaño normal. Pericardio sin alteraciones. Linfonodos hiliares y mediastínicos de tamaño normal. No se observan adenopatías supraclaviculares o axilares. Nódulos tiroideos bilaterales, sin cambios. Vía venosa con extremo en vena cava superior. No se observan lesiones óseas destructivas.
Impresión: Nódulos pulmonares sin cambios al comparar con examen anterior. Bocio nodular.